TC de tórax
Descripción de hallazgos: Árbol tráqueo-bronquial principal permeable. Grandes vasos mediastínicos de trayecto y calibre normal. Pulmones bien insuflados, sin sombras de condensación. Nódulo de 2mm en el segmento anterior del LSI, sin cambios. Nódulo de 2mm en el segmento anterior del LSD, sin cambios. Dos nódulos de 5mm y 2mm en el segmento apicoposterior del LSI, sin cambios. Nódulo de 3mm con atenuación en vidrio esmerilado en el segmento superior del LID, no presente en examen previo. Pequeña banda atelectásica subsegmentaria superior derecha, sin cambios. No se observa derrame pleural. No se observa linfonodos mediastínicos aumentados de tamaño. Corazón de tamaño normal.
Impresión: Nódulos pulmonares de aspecto indeterminado, sin cambios respecto a examen previo, excepto aparición de pequeño nódulo en segmento superior del LID. Banda atelectásica subsegmentaria sin cambios.